TOMOGRAFÍA COMPUTADA DE TÓRAX
HALLAZGOS: Árbol traqueo-bronquial principal permeable. Nódulos pulmonares bilaterales sólidos, de predominio derecho, en número mayor a 10, de distintos tamaños, el mayor de 6 mm en el segmento superior del lóbulo inferior derecho (imagen 205). No se observa imágenes de condensación. Superficies pleurales y pericardio sin alteraciones. Corazón de tamaño normal. Masa sólida hiliar izquierda de aproximadamente 44 x 72 x 62 mm en sus diámetros tranverso, anteroposterior y longitudinal respectivamente, lobulada, de límites parcialmente definidos, que se extiende al mediastino, contacta el arco aórtico y engloba y disminuye el calibre del bronquio fuente izquierdo, la rama izquierda de la arteria pulmonar y sus ramas lobares, sin ocluirlas. Las venas pulmonares izquierdas se encuentran permeables. Aorta y tronco de la arteria pulmonar de calibre normal, permeables. Esqueleto torácico sin lesiones traumáticas ni infiltrativas evidentes.
IMPRESIÓN DIAGNÓSTICA: Masa hiliar izquierda con las características descritas, compatible con conglomerado de adenopatías. Nódulos pulmonares bilaterales que pueden corresponder a implantes secundarios.